Hallazgos: Tráquea y bronquios principales permeables. No se observa alteraciones en el parénquima pulmonar en forma bilateral así como tampoco derrame pleural. Aorta torácica y grandes vasos de calibre conservado. No se identifica linfonodos mediastínicos mayores de 10 mm de diámetro. Corazón de tamaño conservado. No se identifica derrame pericárdico. No se evidencia lesiones óseas traumáticas ni destructivas en esternón, arcos costales y columna dorsal en segmento explorado.
Impresión diagnóstica: Examen sin hallazgos de significado patológico.